INFORME DE TC DE TÓRAX

HALLAZGOS:
Tráquea y bronquios principales permeables. No se observan nódulos pulmonares. Tronco de la arteria pulmonar de calibre normal. Defectos de llene compatibles con trombos en ambas ramas principales de la arteria pulmonar con extensión hacia ramas interlobares y ramas segmentarias de los lóbulos inferiores y lóbulos superiores. Corazón de tamaño normal. Relación VD VI mayor a 1. No se observa derrame pleural. Como variante anatómica se observa cisura accesoria del cayado de la vena ácigos). Catéter de quimioterapia con su extremo distal en tronco venoso braquiocefálico izquierdo. Distensión del esófago con abundante contenido líquido en su interior.

IMPRESIÓN DIAGNÓSTICA:
Tromboembolismo pulmonar bilateral en ramas centrales y segmentarias. Relación VD/VI mayor a 1 lo que puede indicar sobrecarga de éste.